Descripción de hallazgos: Árbol traqueo-bronquial principal, moderado contenido de secreciones en su interior. Se aprecian focos en vidrio esmerilado, de ubicación peribronquial, confluentes, en el lóbulo superior derecho y algo más tenues en el LID. Atelectasia del lóbulo medio y del segmento basal posterior del LII. Derrame pleural leve a moderado a derecha con densidad de agua, no loculado. La cavidad pleural izquierda presenta derrame pleural moderado organizado, asociado a engrosamiento pleural denso en la base con aspecto de pleurodesis antigua. Dentro de la cavidad pleural izquierda, existe un drenaje cuyo extremo distal se encuentra hacía el aspecto posterior y superior del derrame. También hay presencia de leve derrame pericárdico. Mínimo engrosamiento septal liso pulmonar bilateral. Grandes vasos mediastínicos de calibre y trayecto conservado. Corazón de tamaño normal. Leve ateromatosis coronaria. No se identifican adenopatías mediastínicas. Adenopatía axilar derecha de 10 mm. Esqueleto torácico visible sin alteraciones destructivas. Focos escleróticos en el cuerpo vertebral L3 y cabeza humeral derecha. En los cortes visibles de abdomen se aprecia engrosamiento nodular del omento mayor, omento menor y moderada cantidad de líquido libre peritoneal, compatible con carcinomatosis peritoneal. Dilatación de la pelvis renal y del uréter proximal a derecha.
Impresión: Infiltrados en vidrio esmerilado en lóbulos superior e inferior derechos, de posible origen inflamatorio. Derrame pleural bilateral moderado bilateral, a izquierda con signos de organización y un catéter de drenaje in situ. Atelectasias segmentarias en lóbulo medio y basal izquierda. Adenopatía axilar derecha. Hallazgos sugerentes de carcinomatosis peritoneal. Hidroureteronefrosis derecha.